Informe de TC de tórax
Hallazgos: Traquea y bronquios permeables, de calibre y morfología normal. Parénquima pulmonar normal, sin evidencias de lesiones nodulares ni focos de condensación. Superficies pleurales normales. Grandes vasos de configuración y calibre conservado. Corazón de tamaño normal. Linfonodos mediastínicos sin alteración.
Impresión diagnóstica: Sin hallazgos sugerentes de vasculitis.